INFORME DE TC DE TÓRAX

ANTECEDENTES CLÍNICOS:
Tos crónica. No se cuenta con exámenes previos.

HALLAZGOS:
Vía aérea principal permeable, con algunas secreciones en la tráquea y bronquios principales. Divertículo traqueal posterolateral derecho. Engrosamiento difuso de las paredes bronquiales e impactaciones mucosas de la vía aérea periférica en los lóbulos inferiores. No se observa focos de condensación. Banda parenquimatosa de aspecto cicatricial en lóbulo superior derecho. Leve enfisema pulmonar paraseptal. Nódulo pulmonar en vidrio esmerilado en el segmento superior del lóbulo inferior izquierdo de 12 mm (imagen 105). Nódulo sólido 4 mm en el segmento basal anterior del lóbulo inferior derecho (imagen 181). Grandes vasos mediastínicos de calibre conservado. Corazón de tamaño normal. No se observa derrame pericárdico. No se observaron adenopatías. Esqueleto torácico sin lesiones infiltrativas o traumáticas.

IMPRESIÓN:
Nódulo en vidrio esmerilado del lóbulo inferior izquierdo, de naturaleza indeterminada. Se sugiere controlar en 6-12 meses. Leve enfisema pulmonar.